TC de tórax
Hallazgos: Tráquea y bronquios principales permeables. No se identifican imágenes de condensación ni nódulos sospechosos. Bandas atelectásicas bibasales. Pericardio sin alteraciones. No se observa derrame pleural. Drenaje venoso del segmento apicoposterior del lóbulo superior izquierdo hacia la vena braquiocefálica izquierda de una estructura vascular venosa anómala. Restantes grandes vasos mediastínicos de calibre conservado. No se identifican linfonodos mediastínicos mayores de 10 mm. Numerosos linfonodos axilares bilaterales, algunos de morfología redondeada de hasta 10 mm. Esqueleto torácico sin lesiones destructivas ni infiltrativas evidentes. Catéter venoso yugular derecho con extremo distal en vena cava superior.
Impresión diagnóstica: Adenopatías axilares bilaterales. Drenaje venoso anómalo parcial del lóbulo superior izquierdo.